Hallazgos:
Árbol traqueo-bronquial principal permeable. Moderado derrame pleural derecho, con atelectasia pasiva de los segmentos basales del LID. Foco de condensación en el lóbulo medio. Bandas atelectásicas en ambos campos pulmonares. Corazón de tamaño normal. No se observa derrame pericárdico. Grandes vasos mediastínicos de calibre normal. No se observan linfonodos mediastínicos ni hilares aumentados de tamaño. Esqueleto torácico sin lesiones traumáticas ni destructivas.

Impresión:
Moderado derrame pleural derecho, con atelectasia pasiva de los segmentos basales. Foco de condensación en el lóbulo medio.